INFORME DE TC DE TÓRAX

HALLAZGOS:
Árbol traqueo-bronquial principal permeable. Campos pumonares sin imágenes de condensación ni nódulos mayores a 5 mm. Tenues bandas atelectásicas bibasales y dos lesiones quísticas de 7 mm. en el LII y en el LSD. Superficies pericárdica sin alteraciones. No se aprecia derrame pleural ni neumotórax. Corazón de tamaño levemente aumentado. Grandes vasos mediastínicos de trayecto y calibre normales. Ateromatosis cálcica aorto coronaria. No se observan linfonodos mediastínicos aumentados de tamaño. Esqueleto torácico sin lesiones traumáticas ni infiltrativas evidentes. Catéter venoso yugular derecho, con extremo a nivel de la confluencia del tronco venoso braquiocefálico. Pequeñas burbujas aéreas en el tejido celular subcutáneo de la región torácica alta anterior.

IMPRESIÓN DIAGNÓSTICA:
Tenues bandas atelectásicas bibasales. Ateromatosis cálcica aorto coronaria. Leve cardiomegalia.